Descripción de hallazgos:
Examen técnicamente adecuado, con buena opacificación de la arteria pulmonar y sus ramas. No se observan defectos de llene en el árbol arterial pulmonar compatibles con trombos. Tronco de la arteria pulmonar aumentado de calibre, mide 32 mm de diámetro. Grandes vasos mediastínicos sin alteraciones. Cámaras cardiacas de tamaño conservado, con relación VD/VI < 1. Pericardio sin alteraciones. Árbol traqueo-bronquial principal permeable. Se identifican focos de relleno alveolar en ambos lóbulos superiores, asociado a nódulos cetrolobulillares bilaterales, con disposición en árbol en brote de distribución difusa, con predominio en los lóbulos superiores, donde se asocia a engrosamiento septal fino. Atelectasia subsegmentaria del segmento anterior del lóbulo superior derecho. Leve derrame pleural bilateral. Adenopatías mediastínicas, pretraqueales, paratraqueales y subaórticas de hasta 17 mm en su eje menor. Esqueleto torácico sin lesiones traumáticas ni infiltrativas evidentes. Cambios degenerativos de la columna dorsal. Hernia paraesofágica, con ascenso gástrico hacia la cavidad torácica..

Impresión:
Examen sin evidencias de tromboembolismo pulmonar. Los hallazgos descritos en el parénquima pulmonar pueden estar en contexto de un cuadro inflamatorio-infeccioso en evolución. Adenopatías mediastínicas, inespecíficas. Leve derrame pleural bilateral. Aumento de calibre del tronco de la arteria pulmonar, que pudiera estar en contexto de hipertensión pulmonar. Ateromatosis aórtica. Hernia hiatal paraesofágica.